HALLAZGOS:
Árbol traqueo bronquial principal permeable. Tubo traqueal bien posicionado. Parénquima pulmonar de transparencia conservada, existiendo atelectasia pasiva en lóbulos inferiores, en relación a derrame. El derrame pleural bilateral de leve cuantía, no hay engrosamiento significativo de las hojas pleurales. La aorta y la arteria pulmonar son de calibre normal. Vía venosa central, con extremo distal a nivel de la aurícula derecha. Extenso edema difuso del tejido celular subcutáneo y adiposo mediastínico. Sonda enteral por esófago torácico con extremo distal dirigido hacia el estómago. No observo neumotórax ni neumomediastino.